Tomografía computada de tórax
Hallazgos: Volúmenes pulmonares conservados. No se observa imágenes de condensación ni masas. Dos pequeños nódulos de 3 mm en la cisura mayor izquierda. Árbol traqueo bronquial permeable. No hay derrame pleural ni neumotórax. Grandes vasos del mediastino de calibre normal, permeable. Corazón de tamaño normal, sin derrame pericárdico. No observo linfonodos mediastínicos mayores de 10 mm.
Impresión diagnóstica: Dos pequeños nódulos en cisura mayor izquierda con aspecto de linfonodos.